Informe de TC de tórax
Descripción de hallazgos: Vía aérea principal permeable. Leve enfisema pulmonar paraseptal. Derrame pleural derecho leve e izquierdo moderado, con densidad de agua y sin signos de organización. Atelectasia casi completa del lóbulo inferior izquierdo. Atelectasias en banda en la língula, LM y lóbulo inferior derecho. Tenues opacidades en vidrio esmerilado peribroncovasculares bilaterales. Grandes vasos mediastínicos de calibre conservado. Finas calcificaciones parietales aórticas y en el origen de los troncos supraaórticos. Corazón de tamaño normal. Leve a moderado derrame pericárdico. Calcificaciones en arterias coronarias. Linfonodos mediastínicos y retroperitoneales de hasta 10 mm. Sin lesiones óseas de carácter agresivo. Cálculo calcificado en el lumen vesicular. Líquido laminar perihepático y periesplénico.
Impresión: Derrame pleural bilateral, mayor a izquierda. Opacidades en vidrio esmerilado bilaterales, que pueden ser de origen inflamatorio o congestivo. Pequeñas adenopatías mediastínicas y retroperitoneales. Leve a moderado derrame pericárdico. Enfisema pulmonar. Ateromatosis aortocoronaria. Colelitiasis.